TC de tórax

Descripción de hallazgos:
Hernia paraesofágica con ascenso del antro, píloro y parte del cuerpo gástrico hacia la base del hemitórax izquierdo, que determina disminución del calibre de los bronquios de los segmentos basales del lóbulo inferior izquierdo y secundariamente una atelectasia parcial de estos segmentos. Tráquea y bronquios principales permeables. Parénquima pulmonar de estructura normal. Pequeño nódulo calcificado de 2 mm en el segmento apical del lóbulo superior derecho. Superficies pleurales y pericardio sin alteraciones. Corazón de tamaño normal. Grandes vasos mediastínicos de calibre y trayecto conservados. La aorta ascendente mide 30 mm y la descendente 25 mm. El tronco de la arteria pulmonar mide 19 mm. No se observan adenopatías mediastínicas aumentadas de tamaño. Esqueleto torácico sin alteraciones.

Impresión:
Hernia paraesofágica con vólvulo gástrico mesenteroaxial que determina ateletasia parcial de los segmentos basales del lóbulo inferior izquierdo. Ateromatosis aórtica.